Informe de TC de tórax
Descripción de hallazgos: Árbol traqueo-bronquial principal permeable. tubo de traqueostomía bien posicionado. Algunas secreciones en la tráquea distal. Artefacto por movimiento respiratorio hacia las bases pulmonares. No se observan focos de condensación ni nódulos sospechosos. Atelectasias bibasales. Leve derrame pleural izquierdo. No se observa derrame pericárdico. Corazón de tamaño normal. Grandes vasos mediastínicos de calibre y trayecto normales. Ateromatosis cálcica en arco aórtico. No se observa linfonodos mediastínicos aumentados de tamaño. Esqueleto torácico sin lesiones traumáticas ni destructivas. Catéter venoso subclavio derecho con extremo distal en vena cava superior. Sondas enterales con extremo distal visible en estomago y duodeno. Leve enfisema de partes blandas en la región cervical inferior.
Impresión: Leve derrame pleural izquierdo. Atelectasias bibasales. Ateromatosis aórtica.